Informe de TC de tórax

Descripción de hallazgos:
Árbol traqueobronquial principal permeable. Pequeña saliente de perfil posterior de la tráquea proximal a derecha, que pueden corresponder a un divertículo. Elementos de fibrosis caracterizados por abundante panal de abejas de predominio basal, asimétrico, temporalmente heterogéneo y bronquiectasias por tracción. Pequeño foco de condensación perivascular en el segmento superior del lóbulo inferior izquierdo. No se observa derrame pleural ni neumotórax. Pericardio sin alteraciones. Aumento de calibre del tronco de la arteria pulmonar, mide 43 mm. Aorta de calibre conservado con ateromatosis, también presente en troncos supraaórticos. Elongación y tortuosidad de la arteria carótida común izquierda. Corazón levemente aumentado de tamaño, con crecimiento biauricular. Calcificaciones en arterias coronarias y en anillo mitral. No se observan linfonodos mayores de 10 mm. Linfonodos mediastínicos derechos calcificados. Cambios degenerativos multisegmentarios de columna cervical, dorsal y lumbar, sin identificar lesiones de aspecto destructivo. Anterolistesis grado 1 de C4. No es posible descartar covid.

Impresión:
Enfermedad pulmonar difusa, con patrón UIP. Pequeño foco de condensación del lóbulo inferior izquierdo Aumento de calibre significativo de la arteria pulmonar, sugerente de hipertensión pulmonar. Ateromatosis aórtica, supraórtica y de arterias coronarias.